Informe de TC de tórax
Descripción de hallazgos: Árbol traqueobronquial principal permeable. No se observan focos de condensación. Nódulo sólido de 6 mm en el segmento medial del LM (imagen 136). Nódulo subpleural 3 mm en el superior del LID (imagen 147), con aspecto de linfonodo intrapulmonar. Discreto engrosamiento pleuroparequimatoso apical de predominio izquierdo con imagen nodular poligonal de 4 mm adyacente (imagen 54). Superficies pleurales y pericardio sin alteraciones. Corazón de tamaño normal. Grandes vasos mediastínicos de trayecto y calibre conservados. Placas de ateroma calcificadas en arco y aorta descendente. No se observa linfonodos mediastínicos aumentados de tamaño. Nódulo tiroideo paraístmico derecho de 11 mm. Pequeña hernia hiatal. Pequeñas calcificaciones mamarias izquierdas. Esqueleto torácico sin lesiones de aspecto agresivo. Hemangioma de cuerpo vertebral de T9.
Impresión: Nódulo pulmonar en lóbulo medio que se sugiere controlar. Ateromatosis aórtica. Pequeña hernia hiatal. Nódulo tiroideo.